Tomografía computada de tórax

Hallazgos:
Examen limitado por artefacto de movimiento respiratorio. Árbol traqueo bronquial principal permeable. Alteración difusa arquitectura pulmonar caracterizada por disminución de volumen, bronquiectasias por tracción y panalización de distribución preferente basal - periférica. Múltiples focos de condensación asociado a opacidades en vidrio esmerilado, bilaterales parcheadas, con mayor compromiso del campo pulmonar derecho. No se observa derrame pleural. Pericardio fino. Corazón de tamaño global conservado. Grandes vasos mediastínicos son de trayecto normal. El tronco de la arteria pulmonar mide 30 mm. , la aorta ascendente 30 mm. Placas de ateromatosis en aorta ascendente, arco aórtico, aorta descendente y arterias coronarias. Adenopatías paratraqueales bilaterales, subaorticas, paraorticas y subcarinales, la mayor mide 16 mm de diámetro. No se observan lesiones óseas traumáticas ni infiltrativas en esqueleto torácico. La imagen de abdomen superior hay signos de daño hepático crónico.

Impresión diagnóstica:
Extenso relleno alveolar multifocal sugerente de neumonía. Enfermedad pulmonar difusa fibrosante con patrón de UIP. Adenopatias mediastínicas. Ateromatosis aortocoronaria. Signos de daño hepático crónico.